Tomografía computada de tórax

Hallazgos:
Tráquea y bronquios permeables. Dilatación bronquial aislada en el segmento superior del lóbulo inferior, segmento basal anterior y lateral, asociado a leves cambios cicatriciales. No se observan focos de condensación. Pequeño nódulo pulmonar superior derecho de 3 mm, inespecífico (imagen 67). En el lóbulo superior izquierdo se observan dos pequeños nódulos de 3 mm (imagen 113). Nódulos cisurales menores derechos de 3 mm. Superficies pleurales sin engrosamientos o derrame. Aorta torácica y arteria pulmonar de calibre conservado. Corazón de tamaño normal. No se observan adenopatías hiliares o mediastínicas. Linfonodos cervicales inferiores y axilares normales. Estructura ósea sin lesiones destructivas o infiltrativas. Lesiones focales hepáticas, parcialmente evaluables con este estudio sin contraste.

Impresión:
Leves cambios cicatriciales en el lóbulo inferior derecho y bronquiectasias aisladas a este nivel. Pequeños nódulos pulmonares inespecíficos. Lesiones focales hepáticas.